Informe de TC de tórax
Descripción de hallazgos: Árbol traqueo-bronquial principal permeable. Nódulo sólido adyacente a la cisura mayor, en el segmento posterior del lóbulo superior derecho, de 7 mm de diámetro mayor. No se observan imágenes de condensación. Superficies pleurales y pericardio sin alteraciones. Corazón de tamaño normal. Grandes vasos mediastínicos de trayecto y calibre normales. Placas de ateromas calcificadas en el arco aórtico y subclavia derecha. No se observa linfonodos mediastínicos aumentados de tamaño. Esqueleto torácico sin lesiones infiltrativas.
Impresión: Nódulo sólido en el LSD de carácter inespecífico. Ateromatosis cálcica aortica y subclavia derecha.